Hallazgos:
Árbol traqueo-bronquial principal permeable. Pulmones adecuadamente insuflados, sin imágenes de nódulos. Finas densidades lineales, de aspecto cicatrical en aspecto medial del lóbulo medio. Superficies pleurales y pericardio sin alteraciones. Corazón de tamaño normal. Grandes vasos mediastínicos de trayecto y calibre normales. No se observan linfonodos mediastínicos aumentados de tamaño. Esqueleto torácico sin lesiones. Nódulo tiroideo izquierdo, de halo hipodenso, que realza tras la administración de contraste, mide 16 mm.

Impresión diagnóstica:
Examen sin evidencias de diseminación torácica de patología de base. Nódulo tiroideo izquierdo.